Tomografía computada de tórax
Hallazgos: Tráquea y bronquios principales permeables. Bronquiectasias y bronquiolectasias por tracción periféricas de predominio basal, asociadas a un patrón reticular y escaso vidrio esmerilado. No se observa panalización. No se observa focos de condensación ni nódulos de aspecto sospechoso. Grandes vasos mediastínicos de trayecto y calibre normal. Placas ateromatosas calcificadas en la aorta. No se observa derrame pleural. No se observa linfonodos mediastínicos aumentados de tamaño. Corazón de tamaño normal. No se observa derrame pericárdico. Calcificaciones coronarias. Esqueleto torácico sin lesiones infiltrativas ni traumáticas. Incurvación escoliótica de columna dorsal de convexidad derecha. Pequeños nódulos hipodensos tiroideos.
Impresión: Enfermedad pulmonar intersticial difusa fibrosa, con patrón de probable UIP. Ateromatosis cálcica aortica y coronaria. Pequeños nódulos tiroideos.